Informe de TC de tórax

Hallazgos:
En el territorio vascular pulmonar no se observan defectos de llene que sugieran embolia. El tronco de la arteria pulmonar es de calibre normal. Corazón de tamaño normal. La relación VD - VI es menor de 1. Aorta torácica de trayecto y calibre normal. Tubo endotraqueal a la altura de la carina, proyecta hacia el bronquio fuente derecho. Esto último se asocia a disminución de volumen global del pulmón izquierdo, con atelectasia y condensación del lóbulo inferior. No se observa derrame pleural. Linfonodos mediastínicos e hiliares de tamaño normal. Tiroides estructura heterogénea. No se observan lesiones óseas. Aerobilia. Dilatación de la vía biliar. Restos de contraste en la vía biliar y en el estómago.

Impresión:
Examen sin hallazgos sugerentes de embolia pulmonar. Atelectasia pulmonar izquierda y condensación en el lóbulo inferior, posiblemente secundario a intubación monobronquial.